Hallazgos:
Árbol traqueo-bronquial principal permeable. Pulmones sin imágenes de condensación. Pequeños nódulos pulmonares bilaterales, con uno de mayor tamaño que mide 6 mm en el segmento basal lateral del lóbulo inferior izquierdo. Los restantes nódulos son uno de 5 mm adosado a la cisura menor en lóbulo medio (imagen 115), dos de 3 y 4 mm adosadas a la cisura mayor en el lóbulo inferior derecho. (Imágenes 179 y 153 respectivamente). Pequeños nódulos calcificados en lóbulo superior izquierdo, benignos. Superficies pleurales y pericardio sin alteraciones. Corazón de tamaño normal. Grandes vasos mediastínicos de trayecto y calibre normales. No se observan linfonodos mediastínicos aumentado de tamaño. Esqueleto torácico sin lesiones de aspecto destructivo ni infiltrativo evidentes. Hernia hiatal, con ascenso del fondo gástrico al tórax, determinando bandas atelectásicas y disminución de volumen del lóbulo inferior izquierdo. Pequeñas calcificaciones en el plano glandular mamario forma bilateral.

Impresión:
Pequeño nódulo pulmonar de 6 mm, indeterminado. Puede ser controlada entre 6 a12 meses. Hernia hiatal.